TC de tórax

Descripción de hallazgos:
Árbol tráqueo-bronquial principal permeable. Grandes vasos mediastínicos de trayecto y calibre normal. Pulmones bien insuflados, sin imágenes de condensación ni nódulos. Escasas atelectasias subsegmentarias bibasales. No se observa derrame pleural. No se observa linfonodos mediastínicos aumentados de tamaño. Corazón de tamaño normal. No se observan lesiones óseas traumáticas ni destructivas en el esqueleto torácico. Costilla cervical izquierda. Material de osteosíntesis tipo páncreas en la cabeza del húmero derecho.

Impresión:
Examen sin hallazgos patológicos.